Tomografía computada de tórax
Hallazgos: Tráquea y grandes bronquios permeables, de calibre normal. No se demostró bronquiectasias. Parénquima pulmonar de volumen, y arquitectura conservados. Pequeño nódulo calcificado en ambos campos compatible con granuloma. No hay foco de consolidación. Aorta torácica de calibre normal. Las arterias bronquiales son muy finas, se originan desde la aorta descendente proximal. La arteria pulmonar de calibre normal sin defectos de llene. No observo vasos colaterales arteriales sistémicos pulmonares ni signos de malformación vascular pulmonar. Superficies pleurales, pericardio sin alteraciones. No observo lesiones óseas destructivas.
Impresión: Sin hallazgos de significado patológico.